Hallazgos:
Árbol traqueo-bronquial principal permeable. Secreción traqueal. Bandas atelectásicas subsegmentarias en língula, lóbulo medio y lóbulo inferior izquierdo. Atelectasia pasiva parcial de segmentos basales de lóbulo inferior derecho. No se observan nódulos sospechosos. Moderado enfisema centrolobulillar y paraseptal, mayor en las regiones superiores. Derrame pleural leve a izquierda y moderado a derecha, sin signos de tabicación. Corazón aumentado de tamaño. Calcificaciones gruesas en el plano valvular aórtico. Pericardio sin alteraciones. Aorta ascendente de hasta 43 mm. Tronco de la arteria pulmonar de 32 mm. Ateromatosis aórtica, con una placa cálcica aislada en la aorta ascendente distal y otra en el cayado. Ateromatosis de arterias coronarias. No se observan linfonodos mediastínicos aumentados de tamaño. Esqueleto torácico sin lesiones traumáticas ni infiltrativas evidentes.

Impresión:
Ateromatosis aórtica, de arterias coronarias y calcificaciones en el plano valvular aórtico. Dilatación de la aorta ascendente y del tronco de la arteria pulmonar. Cardiomegalia. Derrame pleural leve a izquierda y moderado a derecha. Atelectasia pasiva parcial de segmentos basales de lóbulo inferior derecho. Enfisema pulmonar moderado.